Tomografía computada de tórax

Hallazgos:
Tumor GIST. Se compara con examen de enero de 2019. Hallazgos. Vía aérea principal permeable. Bronquiectasias cilíndricas bilaterales, con algunas impactaciones mucosas de la vía aérea distal. Banda parenquimatosa cicatricial en lóbulo superior izquierdo. Trazas de enfisema pulmonar centroacinar. No se observa focos de condensación. Nódulo pulmonar sólido bien delimitado en el segmento superior del lóbulo inferior izquierdo de 7 mm, que no ha variado respecto a examen previo significativamente. No han aparecido otros nódulos. Nódulos calcificados en lóbulo inferior derecho, benignos. Superficie pleural sin lesiones, no se observa derrame. Tiroides aumentada de tamaño, con nódulos bilaterales, con áreas hipodensas y calcificaciones. Grandes vasos mediastínicos de calibre conservado. Calcificaciones parietales aórticas y en troncos supraaórticos. Corazón de tamaño normal, calcificaciones coronarias. Mínima cantidad líquido pericárdico. No se observaron adenopatías, algunos linfonodos mediastínicos e hiliares derechos calcificados. Calcificación mamaria izquierda. Sin lesiones óseas agresivas. Incurvación escoliótica en columna dorsolumbar de convexidad izquierda. Costilla cervical bilateral.

Impresión:
Nódulo pulmonar izquierdo estable en tamaño. Bronquiectasias bilaterales. Bocio nodular. Ateromatosis aortocoronaria.